Informe de TC de tórax
Hallazgos: Vía aérea principal permeable. Algunas imágenes de impactación mucosa de la vía aérea distal bilateral, algo mayores en el lóbulo inferior derecho. Persisten sin variación significativa los focos de condensación periféricos y el engrosamiento pleuroparenquimatoso de los lóbulos superiores. Se asocian a bronquiectasias quísticas - cilíndricas y algunas opacidades en vidrio esmerilado peribroncovasculares, que se han mantenido estables. También se observan algunos pequeños focos de condensación periféricos en segmentos superiores de ambos lóbulos inferiores y discreto retículo subpleural bilateral, sin variación significativa. No se observa panal. Algunas bronquiectasias por tracción aisladas en la periferia del lóbulo inferior derecho. Tenue patrón de atenuación en mosaico pulmonar bilateral, más acentuado los lóbulos inferiores, menor representación vascular en las zonas de menor densidad. Algunas opacidades nodulares menores de 4 mm. No se observa derrame pleural y ni pericárdico. Corazón de tamaño normal. Arteria pulmonar de calibre conservado. Aorta de calibre y trayecto normales, con placas parietales ateromatosas parcialmente calcificadas. Dilatación de una arteria bronquial derecha de 3 mm que se origina de la aorta descendente, sin cambios. No se observa adenopatías en mediastino. Esqueleto torácico sin lesiones agresivas evidentes.
Impresión diagnóstica: Hallazgos sugerentes de fibroelastosis pleuropulmonar, que impresiona estable al comparar con estudio previo. Signos de bronquiolitis constrictiva.